Hallazgos: Árbol traqueobronquial permeable. Persisten las opacidades en vidrio esmerilado con patrón en mosaico, de predominio basal, con áreas de atrapamiento aéreo. Opacidades reticulares posteriores basales. Nódulo de 5 mm en el segmento apicoposterior de lóbulo superior izquierdo con una de vidrio esmerilado. Nódulos sólidos antes descritos no han presentado variación. Atelectasias subsegmentarias derechas. Las opacidades de ocupación del espacio aéreo peribronquial descritas en lóbulo superior derecho han desaparecido. Superficie pleural y pericardio sin alteraciones. Corazón de tamaño normal. Grandes vasos mediastínicos de trayecto y calibre conservados. No se observan linfonodos aumentados de tamaño. No se observan lesiones infiltrativas evidentes en esqueleto torácico.
Impresión diagnóstica: Enfermedad pulmonar difusa sin cambios significativos respecto a estudio previo. Aparición de un nódulo en la región superior izquierda, posiblemente inflamatorio.